Tomografía computada de tórax

Hallazgos:
Árbol tráqueo-bronquial principal permeable. Grandes vasos mediastínicos de trayecto y calibre normal. Pulmones bien insuflados. Condensación del segmento apicoposterior del LSI. Pequeño nódulo del LSI de 4 mm. Pequeño nódulo calcificado en segmento basal posterior izquierdo. Otro pequeño nódulo de 4 mm en segmento apical posterior de LSI. No se observa derrame pleural. No se observa linfonodos mediastínicos aumentados de tamaño. Corazón de tamaño normal.

Impresión diagnóstica:
Condensación del LSI. Nódulos sólidos pulmonares de naturaleza indeterminada.